TC de tórax

Hallazgos:
Árbol traqueo-bronquial principal permeable. Fenómenos de impactación mucosa periférica en segmentos basales posteriores del LID. Pulmones sin imágenes de condensación. Banda parenquimatosa basal izquierda sugerente de atelectasia subsegmentaria. Nódulo sólido de 5 mm de diámetro en el segmento lateral del lóbulo medio (imagen 71) y dos pequeños nódulo de 3 mm de diámetro en el segmento anterior del LSI (imagen 56) y basal lateral del LID (imagen 104). Bronquiectasias y bronquiolectasias en el LM. Área focal de enfisema en el segmento superior del LID. Superficies pleurales y pericardio sin alteraciones. Corazón de tamaño normal. Grandes vasos mediastínicos de trayecto y calibre normales. Prominencia de arterias bronquiales. Placas ateromatosas, algunas calcificadas del arco aórtico, aorta descendente, coronarias y tronco braquiocefálico. No se observan linfonodos mediastínicos aumentados de tamaño. Tiroides heterogénea. Reservorio de quimioterapia con extremo distal en vena cava superior. Espondilosis dorsal. Disminución de altura de los cuerpos vertebrales de T11 a L1.

Impresión:
Pequeños nódulos pulmonares bilaterales de naturaleza indeterminada. Bronquiectasias en el lóbulo medio. Ateromatosis aórtica, coronaria y de vasos supra-aórticos.